TOMOGRAFÍA COMPUTADA DE TÓRAX

HALLAZGOS:
Arbol traquebronquial principal permeable, con variante anatómica en el lado derecho constituido por un bronquio fuente derecho de mayor longitud que lo habitual el cual se trifurca en bronquio para el lóbulo superior, bronquio para el lóbulo medio y bronquio en lóbulo inferior. Pulmón derecho disminuido de volumen. En este pulmón se observa una vena dilatada que cruza en el eje craneo caudal para desembocar finalmente en la aurícula izquierda a través de una vena pulmonar derecha única. Se observa dilatación de otras ramas venosas tributarias y comunicación con estructuras vasculares extrapulmonares frenicas que resulta difícil precisar si corresponden a ramas venosas o ramas arteriales sistémicas. Importante dilatación del sistema venoso acigos secundario a interrupción congénita de la vena cava inferior. Banda densa en la base pulmonar derecha, con una zona de interrupción a través de la cual se observa paso de estructuras vasculares pulmonares, compatible con un diafragma accesorio. Escasas imágenes de enfisema centrolobulillar distribuidas fundamentalmente en los lóbulos superiores. Banda parenquimatosa en la base pulmonar izquierda, posiblemente secuela quirúrgica. Las estructuras vasculares mediastínicas no presentan alteraciones salvo la dilatación antes mencionada del sistema venoso acigos. Dextroposición del corazón, con cámaras cardiacas de tamaño normal.

IMPRESIÓN:
El conjunto de hallazgos descritos (trifurcación del bronquio fuente derecho, hipoplasia pulmonar, ausencia de vena cava inferior, diafragma accesorio y malformación venosa) son compatibles con un Síndrome veno lobar congénito, aun cuando la vena anómala desemboca en aurícula izquierda.